Tomografía computada de tórax
Hallazgos: Adecuada opacificación de arterias pulmonares. No se identifican defectos intraluminales sugerentes de tromboembolismo pulmonar. Grandes vasos mediastínicos de trayecto y calibre normal. Tronco de arteria pulmonar dentro de limites normales, mide 23mm. Relación ventrículo derecho/izquierdo menor a 1. Árbol tráqueo-bronquial principal permeable. Pulmones bien insuflados. Banda atelectásica basal derecha. Pequeño nódulo de 3mm inespecífico en segmento basal medial del lóbulo inferior derecho Leve derrame pleural bilateral, mayor a derecha, asociado a atelectasia pasiva. No se observa linfonodos mediastínicos aumentados de tamaño. Incidentalmente se observa líquido peritoneal perihepático y periesplénico.
Impresión: Examen sin hallazgos sugerentes de TEP Leve derrame pleural. Ascitis.